Informe de TC de tórax
Antecedentes clínicos: Cáncer de ovario IV, evaluación post quimioterapia. Se compara con tomografía de diciembre de 2017.
Hallazgos: Vía aérea principal permeable. Leve dilatación bronquial en los lóbulos inferiores. No se observa focos de condensación. Persisten sin cambios dos pequeños nódulos de 3 mm en la língula y segmento superior del lóbulo inferior izquierdo (imágenes 140 y 137). No se observa derrame pleural. Superficie pleural lisa. Grandes vasos mediastínicos permeables. Placas de ateroma parcialmente calcificadas aórticas. Corazón con leve aumento de tamaño las aurículas. Calcificaciones coronarias. No se observa derrame pericárdico. Catéter reservorio en región pectoral derecha, con extremo distal en vena cava superior. Linfonodo paracardíaco derecho leve menor tamaño, mide 8 mm (previo 10 mm). Pequeños nódulos hipodensos tiroideos bilaterales. Leve disminución de altura anterior del cuerpo vertebral T5.
Impresión diagnóstica: Pequeños nódulos pulmonares izquierdos, sin cambios. Leve disminución de tamaño de la adenopatía paracardíaca derecha. Ateromatosis aortocoronaria. Leve cardiomegalia. Leve acuñamiento vertebral dorsal medio, de aspecto degenerativo.